Hallazgos:
Árbol traqueo-bronquial principal permeable. Sin focos de condensación ni derrame pleural Nódulo sólido de 4.4 mm en segmento basal posterior del LID. Imagen poligonal intracisural izquierdo de 3.7 mm , compatible con linfonodo. Corazón de tamaño normal. Grandes vasos mediastínicos de trayecto y calibre normales. Aorta ascendente de 35 mm , aorta descendente de 24 y el tronco de la arteria pulmonar mide 25 mm .Ateromatosis aortica con calcificaciones marginales. Catéter venoso subclavio izquierdo con extremo distal en vena cava superior. No se observan linfonodos mediastínicos aumentados de tamaño. Esqueleto torácico sin lesiones. Pequeña imagen ovalada hipodensa , de 3 mm, en aspecto posterior de lóbulo tiroideo izquierdo

Impresión:
Pequeño nódulo pulmonar en LID de naturaleza indeterminada Ateromatosis aortica Pequeño nódulo tiroideo izquierdo